TC de tórax
Hallazgos: Traquea y bronquios principales permeables y de calibre normal Vasos mediastínicos de calibre normal Corazón de tamaño conservado sin derrame pericardico. Campos pulmonares sin imágenes de condensación. Presencia de bulas apicales bilaterales en mayor numero a izquierda de hasta 10 mm Neumotórax izquierdo de leve cuantía asociado a derrame pleural leve ipsilateral.
Impresión diagnóstica: Hidroneumotorax izquierdo leve. Bulas apicales bilaterales.